Hallazgos: Vía aérea central permeable. Pequeño traqueocele en el tercio medio de la tráquea. Pulmones poco insuflados. No identifico focos de condensación ni nódulos sospechosos. Tampoco identifico derrame pleural ni neumotórax. Corazón de tamaño normal, sin derrame pericárdico. Grandes vasos mediastínicos de trayecto y calibre normales. No identifico adenopatías mediastínicas ni hiliares. Nódulo hipodenso en lóbulo tiroideo derecho. Leve edema y enfisema de las partes blandas tóraco-lumbares izquierdas, sin colecciones.
Impresión: Leve edema y enfisema de las partes blandas tóraco-lumbares izquierdas, sin colecciones.